Hallazgos:
Examen técnicamente adecuado, con buena opacificación de la arteria pulmonar y sus ramas. No se observan defectos de llene en el árbol arterial pulmonar compatibles con trombos. Aumento de calibre del tronco de la arteria pulmonar, mide de 30 mm de diámetro. Cámaras cardiacas de tamaño conservado, con relación VD/VI < 1. Ateromatosis de arterias coronarias. Ateromatosis aórtica y de troncos supraaórticos. Árbol traqueo-bronquial principal permeable. Pulmones adecuadamente insuflados, sin imágenes de condensación ni nódulos sospechosos. No se observa derrame pleural. No se observan linfonodos mediastínicos aumentados de tamaño. Fractura antigua del cuarto arco costal izquierdo. Incidentalmente se identifican signos de daño hepático crónico.

Impresión:
Examen sin evidencias de tromboembolismo pulmonar. Aumento de calibre del tronco de la arteria pulmonar. Ateromatosis aórtica y de arterias coronarias.